HALLAZGOS: Árbol traqueobronquial principal permeable. Pulmones adecuadamente insuflados, sin imágenes de condensación. Nódulo sólido en la unión de los segmentos basales lateral y posterior derechos, de 9 mm (imagen 178). Superficies pleurales y pericardio sin alteraciones. Corazón de tamaño normal. Leve cantidad líquido pericárdico. Calcificaciones coronarias. Grandes vasos mediastínicos de calibre normal. Aorta con ateromatosis calcificada. Otra placa ateromatosa parcialmente calcificada en el tronco arterial braquicefálico derecho. No se observa linfonodos mediastínicos aumentados de tamaño. Esqueleto torácico sin lesiones agresivas. Signos de espondilosis y osteocondrosis dorsal. Incidentalmente se identifica esteatosis hepática y al menos dos lesiones focales hipodensas de aspecto quísticas, la mayor de 38 mm.
IMPRESIÓN DIAGNÓSTICA: Nódulo sólido basal derecho, de naturaleza indeterminada. Ateromatosis aórtica, coronaria y de vasos supra-aórticos. Leve derrame pericárdico.